TC de tórax

Hallazgos:
Tráquea y bronquios permeables, de calibre conservado. En el pulmón derecho se observa un pequeño quiste aéreo de 12 mm. y a izquierda un quiste de 11 mm. También hay otras pequeñas imágenes quísticas aisladas de menor tamaño. No se observan focos de condensación. Opacidades en vidrio esmerilado de distribución peribronquial en el lóbulo inferior izquierdo. Superficies pleurales normales, sin derrame. Grandes vasos de trayecto y calibre conservado. Corazón de tamaño normal. Arterio-esclerosis aórtica. Linfonodos hiliares y mediastínicos de tamaño normal.

Impresión diagnóstica:
Escasas imágenes quísticas pulmonares inespecíficas, que pueden estar en el contexto de un síndrome de Sjögren o pequeños quistes enfisematosos. Opacidad en vidrio esmerilado en el lóbulo inferior izquierdo con aspecto de un compromiso inflamatorio-infeccioso.